Descripción de hallazgos: Tubo endotraqueal a aproximadamente 6 cm de la carina. Catéter venoso central yugular izquierdo con extremo distal en aurícula derecha. Sonda enteral avanzada por esófago hacia el abdomen. Árbol tráqueo-bronquial principal permeable. Grandes vasos mediastínicos de trayecto y calibre normal. Derrame pleural bilateral extenso, asociado a condensaciones atelectásicas de ambos lóbulos inferiores. Atelectasia de lóbulo superior derecho y lóbulo medio. No se observa linfonodos mediastínicos aumentados de tamaño. Corazón de tamaño normal. Nódulo tiroideo izquierdo hipodenso de 8 mm. Enfisema subcutáneo Cambios degenerativos de la columna dorsal.
Impresión: Derrame pleural bilateral asociado a focos de condensación y atelectasias segmentarias. Enfisema subcutáneo. Nódulo tiroideo izquierdo